TC DE TÓRAX
HALLAZGOS: Árbol traqueo-bronquial principal permeable. Extenso enfisema de partes blandas en relación al hemitorax izquierdo, que se extiende hacia la zona axilar ipsilateral, en relación a ingreso de tubo de drenaje pleural en el cuarto espacio intercostal izquierdo, el que presenta su extremo distal a nivel del ápice pulmonar izquierdo. Moderado neumotórax izquierdo, asociado a expansión pulmonar ipsilateral parcial. En estas condiciones el parénquima pulmonar presenta engrosamiento septal mejor visualizado en su aspecto superior, asociado a condensación difusa de predominio basal y periférico. Enfisema buloso paraseptal bilateral, asociado a enfisema centrolobulillar derecha. Pulmón derecho adecuadamente insuflado. Presenta foco de condensación asociado a opacidad en vidrio esmerilado periférico en el lóbulo superior derecho, predominantemente en el segmento apical. Focos en vidrio esmerilado dispersos en el lóbulo medio, de naturaleza indeterminada. Nódulo sólido redondeado, de 11 mm en el segmento lateral del LID. La opacidad focal en vidrio esmerilado, de 14 mm descrita en el examen previo en el LSD, no es adecuadamente visualizable en el presente examen. Superficies pleurales y pericardio sin alteraciones. Corazón de tamaño normal. Grandes vasos mediastínicos de trayecto y calibre normales. El tronco de la arteria pulmonar mide 26 mm. Las adenopatías confluentes paratraqueales inferiores derechas y pretraquelaes, han aumentado de tamaño respecto al estudio previo, actualmente la de mayor tamaño mide aproximadamente 50 mm de diámetro mayor y media 36 mm, se ubica en relación al cayado de la vena acigos. En el presente control también se observan adenopatía subacrinales, de hasta 20 mm de diámetro mayor y adenopatía paratraqueales izquierdas, de hasta 13 mm. Esqueleto torácico sin lesiones.
IMPRESIÓN: Neumotórax izquierdo, con tubo de drenaje pleural bien situado. Los hallazgos descritos en relación al parénquima pulmonar izquierdo, pueden estar en el contexto de un edema pulmonar ex-vacuo. Enfisema bufoso paraseptal bilateral y áreas de enfisema centrolobulillar a derecha. Foco de condensación en el LSD, de posible etiología infecciosa. No se puede descartar etiología neoplásica. Se sugiere controlar. Nódulo sólido basal derecho, de naturaleza indeterminada.